Informe de TC de tórax
Descripción de hallazgos: Árbol traqueobronquial principal permeable. Condensación pulmonar que compromete los segmentos posterior y superior del LSD, con imágenes de broncograma aéreo. Atelectasia de la porción declive del LID asociado a derrame pleural laminar. Banda atelectásica del lóbulo medio. Corazón de tamaño normal. Pericardio sin alteraciones. Grandes vasos mediastínicos de trayecto y calibre normales. Linfonodos mediastínicos prominentes. No se aprecia lesiones óseas traumáticas ni destructivas.
Impresión: Foco condensación pulmonar derecho. Leve derrame pleural derecho